TC de tórax

Descripción de hallazgos:
Vía aérea principal permeable. Persisten numerosos nódulos pulmonares de distribución al azar, que han aumentado de tamaño respecto a estudio previo. A modo de ejemplo, en el segmento ápico-posterior del lóbulo superior izquierdo se identificaban nódulos de 10 mm, que previamente medían 8 y 3 mm, respectivamente. También han aparecido algunas pequeñas opacidades nodulares pulmonares bilaterales. No se observan imágenes de condensación, derrame pleural ni neumotórax. Grandes vasos mediastínicos de trayecto y calibre conservados, con algunas placas de ateroma parcialmente calcificadas parietales aórticas. Corazón de tamaño normal. Linfonodos mediastínicos de tamaño normal. Nódulos suprarrenales izquierdos con algunas calcificaciones periféricas, el mayor de aproximadamente 35 mm. Pequeñas imágenes nodulares hipodensas tiroideas bilaterales de hasta 8 mm. Imagen focal esclerótica de 8 mm en el 6° arco costal posterior derecho, sin variaciones respecto a examen previo.

Impresión:
Nódulos pulmonares bilaterales compatibles con implantes secundarios, de mayor tamaño y número que en examen previo. Nódulos suprarrenales izquierdos sugerente de implante. Nódulos tiroideos. Ateromatosis cálcica aórtica.